TC de tórax
Hallazgos: Árbol traqueo-bronquial principal permeable, con engrosamiento de la pared bronquial. Se observa engrosamiento septal liso de predominio en lóbulos inferiores, asociado a pequeñas áreas de vidrio esmerilado y leve derrame pleural bilateral, mayor a derecha. No se identifican imágenes de condensación. Mínimo enfisema. Nódulo de 6 mm en el segmento basal anterior del LID (imagen 216). Corazón de tamaño aumentado, con calcificaciones en arterias coronarias. Pericardio sin alteraciones. Aorta de calibre conservado con algunas calcificaciones parietales del arco aórtico y aorta descendente. Tronco de la arteria pulmonar de calibre aumentado mide 34 mm. Múltiples adenopatías cervicales inferiores y mediastínicas paratraqueales, paraaórticas y subcarinales de hasta 50 mm. Aumento de tamaño de la glándula tiroides. Esqueleto torácico sin lesiones traumáticas ni infiltrativas evidentes. Espondilosis dorsal. Quiste renal izquierdo.
Impresión: Signos de edema intersticial, asociado a engrosamiento bronquial y leve derrame pleural bilateral mayor a derecha. Nódulo pulmonar basal derecho. Mínimo enfisema. Aumento de tamaño cardíaco. Ateromatosis aórtica y coronaria. Adenopatías cervicales inferiores y mediastínicas. Dilatación de la arteria pulmonar.